Informe de TC de tórax
Hallazgos: Árbol tráqueo-bronquial principal permeable. En el parénquima pulmonar no se encontró nódulos no calcificados, persiste un granuloma calcificado del lóbulo superior derecho, sin cambios. En mediastino no se observa adenopatías. Aorta y arteria pulmonar de aspecto normal. Corazón de tamaño normal. No hay derrame pleural ni pericárdico. Elevación del hemidiafragma izquierdo en el contexto de esplenomegalia. No observo lesiones óseas.
Impresión: Sin evidencias de inseminación intratorácica de su enfermedad de base.